Informe de TC de tórax
Descripción de hallazgos: Árbol tráqueo-bronquial principal permeable. Grandes vasos mediastínicos permeables, de trayecto y calibre normal. Pulmones bien insuflados sin imágenes de condensación ni nódulos. Fina banda atelectasica en el segmento anterior del lobulo superior derecho. Densidad lineal de aspecto residual en el segmento basal posterior del lobulo inferior izquierdo. No se observa derrame pleural. No se observa linfonodos mediastínicos aumentados de tamaño. Corazón de tamaño normal. No se observa derrame pericardico. Cateter de quimioterapia con extremo en vena cava superior.
Impresión diagnóstica: Examen sin hallazgos sugerentes de diseminación intratoracica de su enfermedad de base.